TC de tórax
Descripción de hallazgos: Árbol traqueo-bronquial principal permeable. El nódulo subpleural del segmento posterior del LID (imagen 253) ha aumentado de tamaño respecto a control de mayo, mide actualmente 6 mm (antes 2 mm). Un nódulo de 5 mm en el segmento basal lateral del LII (imagen 280), sin cambios. Se ha hecho evidente un nódulo de 5 mm en el segmento basal posterior del LID (imagen 373) y otro de 5 mm en el segmento anterior del LSD (imagen 171) y dos de 2 mm en el segmento basal posterior del LII (imagen 193) y en el segmento ápico posterior del LSI (imagen 160). Superficies pleurales y pericardio sin alteraciones. Corazón de tamaño normal. Calcificaciones coronarias. Grandes vasos mediastínicos de trayecto y calibre normales. Ateromatosis aórtica cálcica. No se observan linfonodos mediastínicos aumentados de tamaño. Discretas lesiones osteolíticas de bordes escleróticos de las costillas 5 y 6 izquierdas sin cambios. Pequeña imagen osteoblástica en el quinto arco costal anterior izquierdo, también sin cambios. Reservorio de quimioterapia en región pectoral izquierda con catéter con extremo distal en vena cava superior.
Impresión: Aumento de tamaño del nódulo subpleural inferior derecho y aparición de pequeños de nódulos pulmonares bilaterales. Ateromatosis aortocoronaria calcificada.